Tomografía computada de tórax
Hallazgos: Árbol traqueo- bronquial principal permeable. Engrosamiento peribroncovascular perihiliar bilateral, de predominio en las regiones medias de los campos pulmonares, que permanece de similar cuantía, excepto en el lóbulo inferior izquierdo, donde ha disminuido. Engrosamiento septal liso basal bilateral, mayor a izquierda, mayor que en estudio previo. Algunos micronódulos mal definidos en lóbulo medio, língula y lóbulo inferior izquierdo, de menor cuantía. El foco de relleno alveolar subpleural del segmento basal posterior del lóbulo inferior izquierdo actualmente corresponde a una opacidad nodular de 6 mm. Superficies pleurales y pericardio sin alteraciones. Corazón de tamaño conservado. Grandes vasos mediastínicos de trayecto y calibre conservados. Linfonodos paracardiacos derechos de hasta 7 mm (previo hasta 10 mm). No se observa adenopatías axilares. Esqueleto torácico sin lesiones traumáticas ni infiltrativas evidentes.
Impresión: Leve disminución del compromiso pulmonar por sarcoma de Kaposi. Disminución de tamaño de las adenopatías paracardíacas derechas y resolución de las adenopatías axilares.